Descripción de hallazgos:
Tráquea y bronquios principales permeables. Parénquima pulmonar con disminución de volumen. Destaca la presencia de engrosamiento reticular y de septos interlobulillares asociado a en vidrio esmerilado y bronquiectasias por tracción de predominio periférico y en segmentos posteriores de lóbulos inferiores. No hay imágenes en panal de abeja, condensaciones ni nódulos pulmonares sospechosos. Quistes subpleurales de hasta 13 mm basal derecho y leve enfisema paraseptal. Pequeños nódulos calcificados bilaterales, benignos. Superficies pleurales conservadas, sin derrame. Varios linfonodos mediastínicos, paraaórticos de 12 mm, retrotraqueal de 10 mm y paratraqueal inferior derecho de 11 mm, algunos con tenue calcificación. Grandes vasos mediastínicos de trayecto y tamaño conservado. Corazón de tamaño normal. Sin derrame pericárdico. No se observa lesiones óseas destructivas. Cálculos en el lumen vesicular.

Impresión:
Compatible con enfermedad pulmonar difusa fibrosante, con patrón de posible UIP. Linfoadenopatías mediastínicas. Colelitiasis.